Informe de TC de tórax
Hallazgos: Arbol tráqueo bronquial principal permeable. No se observa imágenes de condensación. Opacidades lineales bibasales de aspecto hipoventilatorio. Nódulo calcificado de 6 mm en el lóbulo inferior derecho, benigno. No se observa nódulos pulmonares sospechosos. Superficies pleurales y pericárdicas sin alteraciones. No se observa derrame pleural. Grandes vasos mediastínicos son de trayecto conservado. Ateromatosis aórtica y de arterias coronarias. Linfonodos mediastínicos menores a 10 mm, presenta algunos linfonodos calcificados mediastínicos. Esqueleto óseo sin lesiones destructivas. Pequeña hernia hiatal por deslizamiento.
Impresión: Ateromatosis aórtica y de vasos coronarios. Pequeña hernia hiatal.